Hallazgos: Árbol traqueobronquial principal permeable. Pulmones adecuadamente insuflados, sin imágenes de condensación. Nódulo sólido en el segmento basal posterior derecho, de 4 mm (imagen 138). Finas bandas atelectásicas subsegmentarias bibasales. Superficies pleurales y pericardio sin alteraciones. Corazón de tamaño normal. Grandes vasos mediastínicos de trayecto y calibre normales. Linfonodo subaórtico de 5 mm, retrocrural derecho de 7 mm y 2 paratraqueales derechos inferiores, ninguno mayor de 10 mm en el eje corto. Hipercifosis dorsal. Esqueleto torácico sin lesiones agresivas. Contenido líquido hasta el esófago cervical.
Impresión: Nódulos sólido basal derecho inespecífico.